TC DE TÓRAX

DESCRIPCIÓN DE HALLAZGOS:
Tráquea y bronquios principales de bifurcación de calibre normal, permeables. Oclusión por material de baja densidad del bronquio del lóbulo inferior derecho, sugerente de impactación mucosa. Focos de condensación en segmentos lateral del lóbulo medio, en segmento superior y basales del lóbulo inferior derecho así como segmento basal posterior del lóbulo inferior izquierdo y lingular inferior del lóbulo superior ipsilateral. No se observan áreas de cavitación. Pulmones hipo insuflados, no se definen lesiones nodulares pulmonares. Mínimo derrame pleural derecho, que alcanza espesor de 20 mm. Cavidad pleural izquierda libre. Corazón aumentado levemente de tamaño. Calcificaciones valvulares mitrales, aórtica y en arterias renales. Aorta de calibre y trayecto normales. Vena cava superior y troncos supraórticos de calibre conservado. Adenopatía paratraqueal derecha 18 mm y subcarinales de 19 mm. No se identifican lesiones óseas de carácter destructivo. Leves cambios degenerativos de la columna dorsal.

IMPRESIÓN DIAGNÓSTICA:
Extensos focos de condensación pulmonar bilateral, asociado a impactación mucosa bronquial para lóbulo inferior derecho, sugiere neumonía aspirativa. Mínimo derrame pleural derecho. Adenopatías mediastínicas probablemente reactivas. Calcificación mitroaórtica y de arterias coronarias.